Informe de TC de tórax
Descripción de hallazgos: Vía aérea principal permeable. Trazas de enfisema pulmonar centrolobulillar. No se observa focos de condensación. Pequeños nódulos pulmonares bilaterales y opacidad nodular alargada de hasta 9 mm en el segmento anterior del lóbulo superior derecho. No se observa derrame pleural. Tiroides aumentada de tamaño, con nódulo en lóbulo derecho calcificado. Dilatación de la arteria pulmonar hasta 33 mm y calcificaciones parietales en la aorta. Corazón de tamaño normal. No se observa derrame pericárdico. Calcificaciones en arterias coronarias. Pequeña hernia hiatal por deslizamiento. No se identificaron adenopatías. Alteración difusa de la densidad ósea, posiblemente por nefropatía crónica. Lesión ovalada con fina cápsula con densidad tejido adiposo en relación a la musculatura intercostal anterior del segundo arco costal derecho.
Impresión: Pequeños nódulos pulmonares bilaterales de naturaleza indeterminada. Dilatación de la arteria pulmonar. Ateromatosis aortocoronaria. Pequeña hernia hiatal. Bocio nodular. Nódulo de estirpe lipomatosa intercostal derecho.